Descripción de hallazgos: Árbol tráqueo-bronquial principal permeable, con engrosamiento de las paredes bronquiales y leves bronquiectasias subsegmentarias bilaterales. Ha desaparecido la lesión sólida en el segmento basal lateral izquierdo descrita en estudio previo. Pequeñas atelectasias subsegmentarias bibasales. Tenues opacidades en vidrio esmerilado peribronquiales en el lóbulo superior derecho, de distribución parcheada, que impresionan corresponder a focos de aspecto inflamatorio conocidos en regresión. No se observa focos de condensación ni nódulos pulmonares sospechosos. Superficies pleurales y pericardio sin alteraciones. Corazón de tamaño normal. Grandes vasos mediastínicos de trayecto y calibre normal. Placas de ateroma calcificadas en el arco aórtico y segmento proximal de la arteria subclavia izquierda. No se observa linfonodos mediastínicos aumentados de tamaño. Esqueleto óseo torácico sin lesiones infiltrativas. Colecistolitiasis.
Impresión: Resolución de foco masiforme del lóbulo inferior izquierdo, concordante con naturaleza inflamatoria. Opacidades peribronquiales en el lóbulo superior derecho de aspecto inflamatorio en regresión. Pequeñas atelectasias subsegmentarias bibasales. Bronquiectasias subsegmentarias bilaterales. Escasa ateromatosis aórtica y subclavia izquierda calcificada.